TC de tórax
Hallazgos: Examen con adecuada opacificación de la arteria pulmonar y sus ramas, técnicamente limitado por artefacto de movimiento. No logra adecuada insuflación pulmonar. No se observan defectos de llene en el árbol arterial pulmonar compatibles con trombos. Tronco de la arteria pulmonar de 41 mm de diámetro. Cámaras cardiacas aumentadas de tamaño, con relación VD/VI < 1. Grandes vasos mediastínicos sin alteraciones. Linfonodos mediastínicos aumentados de tamaño pretraqueales y en ventana aorto-pulmonar de hasta 8 mm de diámetro menor. Superficies pleurales y pericardio sin alteraciones. Vía aerea central permeable. Pulmones poco insuflados, en estas condiciones se observan opacidades en vidrio esmerilado parcheadas. Foco de condensación basal posterior izquierdo. Leve engrosamiento del intersticio peribroncovascular, mayor hacia las bases, asociado a engrosamiento de la cisura menor y mayor derecha con algunos septos engrosados bibasales sugerente de edema intersticial. Nódulo pulmonar sólido de 11 mm basal anterior derecho.
Impresión: Examen sin evidencias de tromboembolismo pulmonar. Dilatación de arteria pulmonar sugerente de hipertensión pulmonar. Algunos signos de edema intersticial pulmonar. Cardiomegalia. Nódulo pulmonar sólido de naturaleza indeterminada.